Informe de TC de tórax
Hallazgos: Tráquea y bronquios principales permeables. Tubo endotraqueal a aproximadamente 9 mm de la carina. Tenues opacidades parenquimatosas en vidrio esmerilado bilaterales de distribución en parche, de predominio en los lóbulos superiores. Focos de condensación parciales de los lóbulos inferiores bilateral. No se observa neumotórax. Grandes vasos mediastínicos de calibre conservado y permeables. Falta de representación del tronco venoso izquierdo sugerente de trombosis antigua. Corazón aumentado de tamaño, con crecimiento de cavidades derechas. Hay leve cantidad de líquido pericárdico. Linfonodos mediastínicos levemente aumentados de tamaño. Sonda enteral con extremo infradiafragmático. Catéteres venosos yugulares derechos de diálisis con extremo en vena hepática media, y catéter yugular izquierdo con extremo en vena cava superior. Fracturas costales de aspecto antiguo bilaterales. Alteración de la densidad ósea difusa.
Impresión: Las opacidades pulmonares tenues bilaterales descritas pueden estar en contexto de proceso infeccioso o hemorragia alveolar. Focos de condensación parciales de los lóbulos inferiores. Leve derrame pleural bilateral. Cardiomegalia con crecimiento de cavidades derechas. Tubo traqueal en posición baja.